TC de tórax

Hallazgos:
Tráquea y bronquios permeables, de calibre normal. Cambios cicatriciales en el lóbulo superior izquierdo, sin cambios. No se observan nódulos pulmonares sospechosos. En el presente control se observan focos de opacidad en vidrio esmerilado y de condensación de distribución periférica en ambos pulmones, que tienen similares características a las observadas en el estudio previo, sin embargo se observa migración de estas opacidades de las zonas donde se observaban previamente hacia otras zonas del parénquima pulmonar. No se observa derrame pleural. Grandes vasos de trayecto y calibre conservado. Linfonodos mediastínicos de tamaño normal. Corazón sin alteraciones.

Impresión diagnóstica:
Condensación y opacidades en vidrio esmerilado migratorio, sospechoso de toxicidad a drogas.